Informe de TC de tórax
Hallazgos: Extenso derrame pleural derecho loculado, con imágenes de aumento de grosor y enriquecimiento de la pleura parietal. En el espesor de este derrame se observan algunas burbujas de gas en zonas no gravitatorio dependientes. Se observa además aumento de grosor de los planos musculares en el hemitórax derecho, con algunas burbujas de gas en su espesor. Foco de condensación en el lóbulo inferior derecho, posiblemente por atelectasia pasiva. El pulmón izquierdo no presenta alteraciones. El árbol traqueo bronquial principal se observa permeable. No se observa linfonodos mediastínicos aumentados de tamaño. Cámaras cardíacas de tamaño normal. Abundante enfisema subcutáneo en la pared torácica derecha.
Impresión diagnóstica: Las imágenes descritas son sugerentes de un empiema pleural derecho. No es posible descartar un componente infamatorio infeccioso en la pared torácica.